Informe de TC de tórax

Hallazgos:
Tráquea y bronquios principales permeables. Imagen hipo densa ovalada adosada a la pared en bronquio derecho, no oclusiva, que impresiona corresponder a secreciones, eventualmente controlar. Grandes vasos de mediastino de calibre y trayecto normal, corazón de tamaño conservado. A ateroma parcialmente calcificado de arco aórtico, segmento descendente y troncos supraaórticos. No observo adenopatías en mediastino. Vía venosa yugular derecha con extremo distal en vena cava superior. Pericardio sin alteraciones. Moderado derrame pleural bilateral, sin evidencia de encapsulamiento. Determina atelectasia pasiva de aspecto posterior de ambos lóbulos inferiores.

Impresión:
Atelectasia pasiva basal en relación a moderado derrame bilateral. Imagen endo bronquial derecha, posiblemente corresponda a secreciones, se sugiere controlar. Ateromatosis aórtica.